Tomografía computada de tórax
Hallazgos: Árbol traqueo-bronquial principal permeable. Traqueotomía a 50 mm de la carina. Nódulo de densidad de partes blandas, el cual presenta área de densidad grasa (-50 UH), de ubicación subpleural y adyacente al diafragma derecho en segmento basal posterior del LID que mide 17 x 11 mm. Nódulo cisural derecho de 8 mm con especto de linfonodo. Nódulo de 5 mm en el lóbulo inferior derecho (imagen 125). Enfisema centrolobulillar y paraseptal, mayor hacia lóbulos superiores. Engrosamiento de las paredes bronquiales hacia el lóbulo inferior derecho. Opacidades en vidrio esmerilado bibasales, probablemente por decúbito. Superficies pleurales y pericardio sin alteraciones. Corazón de tamaño normal. Grandes vasos mediastínicos de trayecto y calibre normales. No se observan linfonodos mediastínicos aumentados de tamaño. Linfonodo hiliar derecho de hasta 10 mm. Esqueleto torácico sin lesiones traumáticas ni infiltrativas evidentes.
Impresión diagnóstica: Nódulo pulmonar derecho que puede corresponder a una lesión benigna (hamartoma). Se sugiere controlar y eventualmente estudio histológico. Signos inflamatorios bronquiales. Enfisema pulmonar.